TC de tórax
Descripción de hallazgos: Tubo traqueal bien posicionado, bronquios principales permeables. Persiste compromiso pulmonar caracterizado por relleno alveolar multifocal en ambos campos, que no ha variado significativamente al comparar con estudio previo, ha aumentado el derrame pleural bilateral levemente. En el mediastino persisten linfonodos paratraqueales inferiores y subcarinales que no superan los 10 mm., sonda enteral en esófago torácico con extremo distal dirigido al abdomen. No observo neumotórax ni neumo-mediastino. Corazón aumentado de tamaño. Arteria pulmonar aumentada de calibre (3.6 cm.). Resto del estudio sin variación significativa.
Impresión diagnóstica: Control de compromiso pulmonar difuso con patrón de relleno alveolar multifocal que no experimentado variaciones significativas, dentro de los diagnósticos diferenciales se plantea neoplasia con diferenciación mucinosa. Derrame pleural bilateral de leve mayor cuantía que en estudio previo. Resto del estudio sin variaciones significativas.